TC de tórax
Hallazgos: Vía aérea principal permeable. No se observa focos de condensación. Aumento de tamaño de los nódulos pulmonares de distribución aleatoria, a modo de ejemplo, un nódulo del segmento basal anterior del lóbulo inferior derecho de 3,5 mm en examen previo, actualmente mide 6 mm (imagen 202), otro de 2 mm subpleural del segmento basal lateral del lóbulo inferior izquierdo aumentó de 2 a 4 mm (210) y han aparecido varios nódulos de similares características, algunos de distribución subpleural. Superficie pleural y pericardio sin alteraciones. Grandes vasos mediastínicos de calibre conservado. Corazón de tamaño normal. No se observan linfonodos mediastínicos aumentado de tamaño. Lesión ósea insuflativa del proceso transverso izquierdo de T9 sin cambios respecto estudio previo.
Impresión: Aumento de tamaño y número de los nódulos pulmonares bilaterales. Lesión ósea del proceso transverso izquierdo de T9 sin cambios.